TOMOGRAFÍA COMPUTADA DE TÓRAX

DESCRIPCIÓN DE HALLAZGOS:
Catéter de hemodiálisis subclavio izquierdo con su extremo distal en vena cava superior. Árbol traqueo bronquial principal de calibre conservado y permeable. Algunas áreas de enfisema paraseptal en lóbulo superior derecho. Nódulo calcificado de 3 mm en el segmento basal anterior del lóbulo inferior derecho. Áreas de condensación pulmonar en los segmentos basales posteriores de ambos lóbulos inferiores. No se observa neumotórax. Derrame pleural laminar a izquierda. Aorta torácica, tronco de arteria pulmonar y troncos arteriales supraaórticos de calibres normales y permeables. Corazón de tamaño normal, sin derrame pericárdico. No se observan linfonodos mediastínicos mayores a 10 mm.

IMPRESIÓN:
Focos de condensación pulmonar bibasales. Nódulo pulmonar derecho de aspecto benigno. Enfisema paraseptal derecho. Derrame pleural laminar izquierdo.